Informe de TC de tórax
Hallazgos: Vía aérea central principal permeable. Extensas opacidades en vidrio esmerilado que ocupan gran parte de todos los lóbulos pulmonares, de distribución predominante periférica y algo menor peribronquial. Hacia el aspecto posterior de los lóbulos inferiores se observan además pequeños focos de consolidación periféricos y bandas parenquimatosas. Corazón de tamaño normal. Calcificación en el plano valvular aórtico. No se observa derrame pleural ni pericárdico. Grandes vasos mediastínicos de calibre conservado. Tronco de la arteria pulmonar de 24 mm. Escasas calcificaciones en el arco y aorta descendente. Linfonodos mediastínicos menores de 10 mm. Esqueleto torácico sin lesiones agresivas evidentes. Vesícula biliar sobredistendida, mide 42 mm en su eje transverso, inespecífico. No asocia cambios inflamatorios perivesiculares en segmentos visibles del abdomen.
Impresión: Hallazgos altamente sugerentes de neumonía por Sars-Cov-2. Ateromatosis aórtica.